TC de tórax
Hallazgos: Adecuada opacificación de la arteria pulmonar y sus ramas. No se observa defectos de llene. Tronco de la arteria pulmonar mide 2.8 cm. Corazón aumentado de tamaño. Relación VD/VI menor a 1. Aorta elongada y tortuosa, a nivel de la aorta ascendente mide 34 mm de diámetro. Presenta algunas placas ateromatosas calcificadas en su pared. No se observa linfonodos mediastínicos aumentados de tamaño Árbol tráqueo-bronquial principal permeable. Banda atelectásica lineal a nivel del segmento superior del lóbulo inferior derecho asociado a condensaciones bibasales Leve derrame pleural bilateral.
Impresión: Examen negativo para TEP. Condensaciones basales bilaterales. Leve derrame pleural bilateral. Cardiomegalia. Elongación aórtica.